INFORME DE TC DE TÓRAX
DESCRIPCIÓN DE HALLAZGOS: Árbol traqueobronquial principal permeable. Atelectasias subsegmentarias de aspecto cicatricial biapicales y en los segmentos mediales bilaterales. Opacidades reticulares subpleurales bilaterales, sin un claro gradiente ápico-basal, con algunas bronquielectasias por tracción. No se observan fenómenos de panalización. Algunas opacidades parcheadas en vidrio esmerilado de predominio centrolobulillar confluentes en los segmentos medial del LSD, superior del LID y basales posteriores del LII, no presentes en examen previo. Nòdulos centrolobulillares con distribución de tipo árbol en brote, especialmente en lóbulos superior en inferior a derecha. Corazón de tamaño normal. No se observa derrame pericárdico Dilatación del tronco de la arteria pulmonar hasta 32 mm. Como variante de la normalidad se aprecia el origen de la arteria carótida común izquierda desde el tronco braquicefalico derecho. Ateromatosis de la aorta y sus ramas coronarias y supraaórticas. Linfonodos paratraqueales derechos de hasta 8 mm. No se observa derrame pleural. No se observan lesiones destructivas del esqueleto torácico.
IMPRESIÓN: Opacidades en vidrio esmerilado bilaterales y nódulos con distribución en árbol en brote, que pudieran estar en contexto de un cuadro inflamatorio intercurrente. Correlacionar con antecedentes clínicos Enfermedad intersticial pulmonar con elementos de fibrosis, inconsistente con UIP, sin variaciones significativas. Cambios cicatriciales pulmonares apicales y mediales, sin cambios significativos. Dilatación del tronco de la arteria pulmonar. Ateromatosis aortocoronaria.